TOMOGRAFÍA COMPUTADA DE TÓRAX

HALLAZGOS:
Vía aérea traqueo bronquial permeable. El nódulo lingular inferior (imagen 94) mide 4 mm (previamente 2 mm). Dos nódulos en el segmento superior del LID de 3 mm cada uno (imágenes 50 y 72), sin cambios. Superficies pleurales y pericárdicas sin alteraciones. No se observa derrame pleural. Corazón de tamaño normal. Grandes vasos mediastínicos de trayecto y calibre normales. No se observan linfonodos mediastínicos mayores a 10 mm. Esqueleto torácico sin lesiones destructivas. Cambios degenerativos en segmentos torácicos de columna.

IMPRESIÓN:
Aumento de tamaño de nódulo pulmonar lingular inferior.